TOMOGRAFÍA COMPUTADA DE TÓRAX

HALLAZGOS:
Árbol traqueobronquial principal permeable. Cambios cicatriciales y material de sutura en los segmentos apical y posterior del lóbulo superior derecho. Pequeño nódulo pulmonar triangular en el segmento anterior del lóbulo superior derecho (imagen 113), sin variaciones y con aspecto de linfonodo intrapulmonar. No se observa nódulos de aspecto sospechoso. Banda atelectásica lingular y en lóbulo medio. No se observa derrame pleural. Dilatación del tronco de la arteria pulmonar, que mide 32 mm, con relación arteria pulmonar / aorta mayor de 1. Restantes grandes vasos mediastínicos de calibre y trayecto conservados. Corazón de tamaño normal. Pericardio sin alteraciones. Significativa disminución de tamaño del nódulo mediastínico prevascular, actualmente mide 6 mm (antes de 12 mm). Linfonodos mediastínicos de tamaño normal. Estructura ósea sin lesiones destructivas o infiltrativas evidentes. Elementos de sutura en esófago distal.

IMPRESIÓN:
Nódulo mediastínico anterior, de significativo menor tamaño. Dilatación del tronco de la arteria pulmonar, lo que puede traducir hipertensión pulmonar.